Descripción de hallazgos: Árbol traqueo-bronquial principal permeable. No se observa imágenes de condensación ni nódulos sospechosos. Leve neumotórax izquierdo y pequeño neumotórax residual apical derecho. Material de sutura e imágenes quísticas aéreas biapicales de hasta 14 mm. No se observa derrame pleural. Pericardio sin alteraciones. Corazón de tamaño normal. Grandes vasos mediastínicos de trayecto y calibre normales. No se identifica linfonodos mediastínicos aumentados de tamaño. No se observa lesiones óseas infiltrativas ni destructivas.
Impresión diagnóstica: Leve neumotórax izquierdo. Bulas apicales bilaterales.